Tomografía computada de tórax
Descripción de hallazgos: Traquea y bronquios principales permeables. Pulmones poco insuflados, con atelectasia bibasal. No observo masas pulmonares. No observo derrame pleural. Hay moderado derrame pericárdico. Aorta torácica de calibre normal. Arteria pulmonar mide 29 mm. No hay adenopatías mediastínicas, hiliares ni supraclaviculares. Incidentalmente se ve un aumento difuso del tamaño de la tiroides. Hay una elevación localizada de la porción más anterior del hemidiafragma derecho, cuyo aspecto sugiere adelgazamiento focal del diafragma o eventración. No hay variación significativa respecto a examen previo.
Impresión: Bocio difuso. Derrame pericárdico leve. Elevación del hemidiafragma derecho, estable.